Descripción de hallazgos:
Arbol traqueobronquial principal permeable. No se observan imágenes de condensación. Nódulo pulmonar de 3 mm situado en segmento anterior del lóbulo superior derecho. Nódulos subpleurales, el mayor de 3 mm, ambos ubicados en segmento basal lateral del lóbulo inferior izquierdo. Dos nodulos en LID, de 3 y 4 mm en segmentos basales lateral y posterior. Pequeña lesión nodular calcificada de 5 mm en pleural parietal basal izquierda. No se observa derrame pleural ni neumotórax. Grandes vasos mediastínicos de calibre y trayecto normal. Corazón de tamaño normal. No se observa derrame pericárdico. Linfonodos mediastínicos de tamaño normal.

Impresión:
Nódulos pulmonares de aspecto inespecífico.